Informe de TC de tórax
Descripción de hallazgos: Árbol traqueo-bronquial principal permeable. Enfisema pulmonar leve, de distribución preferente paraseptal y predominio en los lóbulos superiores, sin cambios respecto a estudio previo. Opacidades reticulares de limitada extensión, en distribución subpleural y predomino en lóbulos inferiores, escasas bronquiolectasias asociadas, sin panal. Con respecto a estudio precedente las alteraciones pulmonares descritas no han variado. Opacidad poligonal plana adyacente la cisura menor, de aproximadamente 7 mm el eje axial (imagen 174) de aspecto benigno y que no ha variado. No se identifican focos de condensación ni nódulos sospechosos. Superficies pleurales y pericardio sin alteraciones. Corazón de tamaño normal. Grandes vasos mediastínicos de trayecto y calibre normales. Escasas placas ateromatosas calcificadas en el arco aórtico. No se observan linfonodos mediastínicos aumentados de tamaño. Esqueleto torácico sin lesiones traumáticas ni infiltrativas evidentes.
Impresión diagnóstica: Leve enfisema pulmonar asociado a bronquiolitis respiratoria con fibrosis, no hay cambios significativos con respecto a estudio previo.